Informe de TC de tórax
Descripción de hallazgos: Árbol traqueo-bronquial principal permeable. No se identifica focos de condensación. Leve enfisema centrolobulillar y paraseptal. Tenues opacidades centrolobulillares, algunas con apariencia de árbol en brote en los lóbulos superiores de predominio a derecha. Nódulos pulmonares sólidos de 3 y 2 mm en el segmento lateral del lóbulo medio (imagen 48 y 51). Leve derrame pleural derecho. Corazón de tamaño normal. Extensa calcificación de la válvula aórtica. Calcio score de 2599 unidades Agatston (UA). Aorta ascendente de 35 mm de diámetro, sin calcificaciones. Se identifican placas ateromatosas calcificadas en el arco aórtico y aorta descendente. Placa de calcio aislada en arterias circunfleja. Resto de los grandes vasos mediastínicos de trayecto y calibre normales. Adenopatías paratraqueales superiores derechas de hasta 10 mm No se observan otros linfonodos mediastínicos aumentados de tamaño. Esqueleto torácico sin lesiones traumáticas ni infiltrativas evidentes. Tiroides levemente aumentada de tamaño con nódulo de 9 mm en el lóbulo izquierdo.
Impresión: Valvulopatía aórtica. Índice de calcio de 2599 UA. Leve enfisema pulmonar. Signos de bronquiolitis respiratoria. Derrame pleural marginal derecho. Ateromatosis aórtica y coronaria. Nódulo tiroideo izquierdo.